Tomografía computada de tórax
Antecedentes clínicos de neumonía por influenza tratada. Se dispone de tomografía computada previa del 27 julio del 2018 para comparar. Hallazgos. Se ha resuelto bronquiolitis exudativa pulmonares derechas visibles en estudio previo. Persiste leve engrosamiento bronquial inflamatorio en segmentos del lóbulo superior ipsilateral asociado a algunos tapones mucosos. Persisten bandas atelectásicas subsegmentaria en ambas bases pulmonares y lóbulo medio, sin cambios. Imagen nodular mal definida en vidrio esmerilado en segmento superior del lóbulo inferior izquierdo, sub cisural de 9 mm parcialmente definida (imagen 155). No evidencia áreas sólidas. No se han agregado focos de condensación ni lesiones nodulares pulmonares. No hay evidencias de derrame pleural. Corazón de tamaño y configuración normales. Arteria pulmonar de calibre normal. Aorta de calibre normal, levemente elongada, con placa ateroma calcificadas en las paredes. Tronco vasculares supraaórticos con placas de ateroma calcificadas en segmentos proximales. No se han agregado adenopatías en mediastino. Pequeña hernia de bochdalek lateral derecha sin variación. Pared del tórax sin lesiones. No se han agregado lesiones óseas destructivas. Persisten hemangioma y cambios degenerativos dorsolumbares.
Impresión: Resolución de bronquiolitis infecciosa pulmonar derecha. Persiste engrosamiento bronquial inflamatorio en lóbulo superior derecho en la actualidad. Imagen seudonodular en vidrio esmerilado del lóbulo inferior izquierdo, de carácter indeterminado, se sugiere controlar. Resto examen sin variaciones significativas.